TC de tórax
Hallazgos: Tráquea y bronquios principales permeables. Han disminuido los focos de relleno alveolar bilaterales, significativamente en el lóbulo superior derecho, lóbulo medio y lóbulo inferior derecho. Persisten tenues áreas en vidrio esmerilado, sin cambios significativos Leve derrame pleural bilateral, de mayor cuantía que en estudio previo. Atelectasias pasivas bilaterales. No se observa derrame pericárdico. Corazón de tamaño normal. Ateromatosis cálcica de arterias coronarias. Grandes vasos mediastínicos de trayecto y calibre normal. Persiste el compromiso adenopático a nivel cervical inferior y mediastínico, sin cambios significativos respecto estudio previo. Catéter venoso yugular derecho con extremo distal en vena cava superior. Resto del examen sin variación.
Impresión: Disminución de los focos de relleno alveolar y persistencia de opacidades en vidrio esmerilado, sin cambios significativos. Leve derrame pleural bilateral, de mayor cuantía. Resto del examen sin cambios significativos.